TC de tórax
Descripción de hallazgos: Volúmenes pulmonares conservados. No se observa masas o imágenes de condensación. Árbol traqueo bronquial permeable y de calibre normal. Corazón de tamaño normal, sin derrame pericárdico. Aorta torácica, troncos supraaórticos y arteria pulmonar permeables, de calibre normal. No se observa linfonodos mediastínicos mayores de 10 mm. No hay derrame pleural.
Impresión: Sin signos de diseminación macroscópica intratoracica